Informe de TC de tórax
Descripción de hallazgos: Vía aérea principal permeable. No se observa focos de condensación. Nódulo pulmonar sólido de 6 mm en el segmento basal lateral del lóbulo inferior izquierdo. Leve enfisema pulmonar paraseptal y opacidades pulmonares lineales irregulares y en vidrio esmerilado subpleurales en los lóbulos superiores. No se observa derrame pleural. Grandes vasos mediastínicos permeables y de calibre normal. Corazón de tamaño normal. Calcificaciones coronarias. No se observa derrame pericárdico. No se identifica adenopatías. Pequeños nódulos tiroideos bilaterales. Esqueleto torácico sin lesiones infiltrativas.
Impresión: Pequeño nódulo pulmonar basal izquierdo, de naturaleza indeterminada. Leve enfisema pulmonar y cambios parenquimatosos en lóbulos superiores, posiblemente relacionados con hábito tabáquico. Ateromatosis coronaria. Nódulos tiroideos.